TC DE TÓRAX

HALLAZGOS:
Tráquea y bronquios principales permeables. Masa pulmonar periférica de 40 mm en lóbulo inferior izquierdo , contacta con la pleura diafragmática en una extensión de 28 mm, sin signos evidentes de invasión . Se identifican 6 lesiones satélites de hasta 10 mm ubicadas en el mismo lóbulo y pleura circundante. Otros nódulos pulmonares bilaterales menores a 5 mm, algunos de ellos calcificados. Conglomerado adenopático en el hilio izquierdo de hasta 66 mm que amputa el bronquio lobar inferior . Linfonodos mediastínicos aumentados de tamaño (mayores de 10 mm en el eje menor): subcarinales, paratraqueales inferiores bilaterales, prevasculares, paraesofágico) Enfermedad pulmonar difusa caracterizada por reticulo intralobulillar y bronquiolectasias por tracción de distribución predominantemente cortical No se observa derrame pleural. Leve enfisema paraseptal y algunas bronquiectasias por tracción en relación a osteofitos de cuerpos vertebrales. Derrame pericárdico leve . Corazón de tamaño normal. Aorta de calibre normal, con placas de ateroma calcificada. Arteria pulmonar aumentada de calibre, mide 32 mm a nivel del tronco. Litiasis parcialmente calcificadas en vesícula biliar.

IMPRESIÓN:
Masa pulmonar en el lóbulo inferior izquierdo de aspecto neoplásico asociada a nódulos satélites, con adenopatías hiliares izquierdas y mediastínicas. Enfermedad pulmonar intersticial difusa fibrosante . Ateromatosis aórtica. Aumento de calibre de la arteria pulmonar, que puede estar en contexto de hipertensión pulmonar. Colelitiasis.